INFORME DE TC DE TÓRAX

HALLAZGOS:
Tráquea y bronquios fuentes permeables. Tubo traqueal a 56 mm de la carina. Tapones mucosos en bronquios segmentarios basales posterior y lateral del lóbulo inferior derecho. Opacidades en vidrio esmerilado pulmonares bilaterales de distribución perihiliar, asociadas a focos de condensación peribroncovasculares en los lóbulos inferiores, mayor a derecha y en el lóbulo superior izquierdo. No se identifica nódulos sospechosos. Derrame pleural leve derecho y laminar izquierdo. No se observa neumotórax. Grandes vasos mediastínicos de calibre conservado. Dilatación de arterias bronquiales hasta 3 mm. Corazón de tamaño levemente aumentado. Leve aumento de grosor de las paredes del VI. No se observa derrame pericárdico. Algunos linfonodos mediastínicos menores de 10 mm. Sonda enteral avanzada a abdomen. Catéter central subclavio derecho con extremo distal en vena cava superior. Esqueleto torácico sin lesiones infiltrativas.

IMPRESIÓN DIAGNÓSTICA:
Focos de condensación y vidrio esmerilado bilaterales compatibles con compromiso inflamatorio - infeccioso pulmonar. Considerar germen oportunista. Mínimo derrame pleural bilateral. Leve dilatación de arterias bronquiales. Leve cardiomegalia e hipertrofia ventricular izquierda.